Descripción de hallazgos:
Árbol traqueo-bronquial principal permeable. Pulmones adecuadamente insuflados, sin imágenes de condensación. Múltiples nódulos pulmonares en vidrio esmerilado bilaterales. Los de mayor tamaño, ubicados en el lóbulo medio (imagen 142 y 152), no han variado significativamente de tamaño. Ha aparecido pequeño nódulo solido de 3 mm en lóbulo medio (imagen 182). Superficies pleurales y pericardio sin alteraciones. Corazón de tamaño normal. Grandes vasos mediastínicos de trayecto y calibre normales. Arteria subclavia derecha aberrante como variante anatómica. No se observan linfonodos mediastínicos aumentados de tamaño. Esqueleto torácico sin lesiones destructivas o infiltrativas evidentes.

Impresión diagnóstica:
Nódulos pulmonares subsólidos bilaterales, de naturaleza indeterminada, sin cambios significativos. Pequeño nódulo solido derecho que no se encontraba en examen previo.